TOMOGRAFÍA COMPUTADA DE TÓRAX
HALLAZGOS: Árbol traqueo-bronquial principal permeable. Leve engrosamiento las paredes bronquiales, similar magnitud en estudio previo. Patrón reticular difuso de distribución subpleural, mayor en las bases pulmonares, asociado a bronquioloectasias por tracción e imágenes quísticas tipo “panal de anejas” mayor en las bases pulmonares, de similar extensión en estudio previo. Leve enfisema paraseptal y centrolobulillar. No se observan imágenes de condensación. Superficies pleurales y pericardio sin alteraciones. Corazón de tamaño normal. Calcificación valvular aórtica y de válvula mitral. Hipertrofia lipomatosa del septum interauricular.. Lipomatosis mediastínica. Grandes vasos mediastínicos de calibre y trayecto normales. Ateromatosis aortica leve y coronaria. Linfonodo peri esofágico derecho aumentado de tamaño, mide 10 mm, sin cambios, inespecífico. No se observan otros linfonodos aumentados de tamaño. Esqueleto torácico sin lesiones traumáticas ni infiltrativas evidentes.
IMPRESIÓN DIAGNÓSTICA: Signos de enfermedad pulmonar difusa, con patrón de UIP, de similar extensión en estudio previo. Enfisema pulmonar leve. Ateromatosis aortica y coronaria.